TC de tórax

Antecedentes:
CA gástrico. Etapificación.

Descripción de hallazgos:
Tráquea y bronquios principales permeables. Estructuras vasculares mediastínicas de trayecto y calibre normales. Múltiples nódulos pulmonares bilaterales de distribución difusa, de distintos tamaños, alcanzando hasta 11 mm de diámetro los mayores. Adenopatías cervicales inferiores. Adenopatías mediastínicas prevasculares, paratraqueales inferiores y subcarinales. Adenopatías hiliares bilaterales. Derrame pleural bilateral de leve moderada cuantía. Discreta deformidad en cuña del cuerpo vertebral D4 por aplastamiento de su plataforma superior. Corazón de tamaño normal. Pericardio fino. Grandes vasos mediastínicos de trayecto y calibre normales. Calcificaciones parietales aórticas.

Impresión:
Hallazgos compatibles con enfermedad metastásica diseminada.